TC de tórax

Hallazgos:
Arteria pulmonar adecuadamente contrastada, tiene una densidad de 550 UH. Se observa aumentada de calibre, mide 32 mm a nivel del tronco. Se observa un pequeño defecto de llenado central en una rama para el segmento superior del lóbulo inferior derecho. No observo otros defectos de llenado sugerentes de tromboembolismo pulmonar. Aorta permeable de calibre normal. Adenopatías mediastínicas calcificadas. Corazón de tamaño normal con relación VD / VI menor de 1. Tráquea y bronquios principales permeables. Atelectasia subsegmentarias basales derechas asociada a leve derrame pleural ipsilateral. No se observan focos de condensación ni masas pulmonares.

Impresión:
Tromboembolismo pulmonar en rama para el segmento superior del lóbulo inferior derecho. Signos de hipertensión pulmonar. Leve derrame pleural derecho asociado a atelectasias subsegmentarias ipsilaterales.